TC DE TÓRAX

HALLAZGOS:
Vía aérea central permeable. No se observa focos de condensación ni nódulos sospechosos. No se identifica derrame pleural ni pericárdico. Corazón de tamaño normal. Grandes vasos mediastínicos de trayecto y calibre normales. No se observa adenopatías mediastínicas, hiliares ni axilares. Tiroides levemente aumentada de volumen con algunas lesiones nodulares hipodensas bilaterales de hasta 5 mm. No se observa lesiones óseas traumáticas ni infiltrativas.

IMPRESIÓN:
Sin evidencia de diseminación torácica. Pequeños nódulos tiroideos bilaterales.